Hallazgos: Vía aérea central permeable. Ascenso del hemidiafragma izquierdo, con atelectasia parcial del lóbulo inferior. No se observa focos condensación ni nódulos sospechosos. Nódulo subpleural sólido de 6 mm ubicado en el segmento basal posterior del LID (imagen 227), sin cambios. Otros dos pequeños nódulos de 2 mm calcificados, benignos. Trazas de enfisema centroacinar en lóbulo inferior derecho y leve enfisema paraseptal de predominio superior. Lesión quística de 15 mm basal derecho. Superficies pleurales sin alteraciones. Corazón de tamaño normal. No se observa derrame pericárdico. Grandes vasos mediastínicos de trayecto calibre normales. Ateromatosis cálcica del arco aórtico y el origen de la arteria subclavia izquierda. No se observa adenopatías mediastínicas, hiliares ni axilares. Nódulos hipodensos tiroideos bilaterales de hasta 14 mm. No se observa lesiones óseas traumáticas ni infiltrativas evidentes en el esqueleto torácico.
Impresión: Estudio sin evidencia diseminación intratorácica del primario conocido. Leve enfisema pulmonar. Ateromatosis aórtica. Nódulos tiroideos.